DESCRIPCIÓN DE HALLAZGOS: Árbol tráqueo-bronquial principal permeable. Disminución de calibre relativo del lumen de la traquea proximal, alcanzando un diámetro transversal de 8 mm. Grandes vasos mediastínicos de trayecto y calibre normal. Aorta con calcificaciones parietales. Pulmones bien insuflados, sin sombras de condensación. Se observa nódulo de 2 mm de diámetro en segmento apicoposterior del lóbulo superior izquierdo, sin cambios respecto a tomografía previa. No se observa derrame pleural. No se observa linfonodos mediastínicos aumentados de tamaño. Corazón de tamaño normal. Catéter con reservorio que ingresa a nivel de vena subclavia izquierda con extremo distal a nivel de vena cava superior.
IMPRESIÓN: Nódulo pulmonar en segmento descrito de naturaleza indeterminada, estable en tamaño.